INFORME DE TC DE TÓRAX

DESCRIPCIÓN DE HALLAZGOS:
Se obtiene contraste adecuado de la arteria pulmonar hasta ramas segmentarias, aunque con artefactos de movimiento en las bases, lo que dificulta la evaluación de ramas segmentarias en esa zona. Dada cuenta de esa limitación, no se observa defecto de llene sugerente de trombo. Tronco de la arteria pulmonar de calibre normal. Cámaras cardíacas de tamaño normal. Pericardio fino. No se observa foco de condensación pulmonar ni evidencia de derrame pleural. Tráquea y bronquios principales permeables.

IMPRESIÓN DIAGNÓSTICA:
Sin evidencias de tromboembolia pulmonar